Tomografía computada de tórax
Hallazgos: Tráquea y bronquios permeables, de calibre conservado. Escasas imágenes de enfisema pulmonar. Patrón de aumento de densidad en vidrio esmerilado y de opacidades lineales intralobulillares en las regiones basales y periféricas, con discreta dilatación bronquial en las regiones posteriores de los lóbulos inferiores. No se observan nódulos, focos de condensación ni imágenes de atrapamiento aéreo. Superficies pleurales normales. Grandes vasos mediastínicos de trayecto y calibre normal. Placa de calcio en la pared aórtica y tronco arterial braquio cefálico derecho. Corazón de tamaño normal. Pericardio sin alteraciones. Linfonodos hiliares y mediastínicos de tamaño normal. Pequeños cálculos vesiculares, como hallazgo incidental.
Impresión: Signos de enfermedad pulmonar intersticial inicial, sin atributos específicos de neumonía intersticial usual, podría corresponder a una neumonía intersticial no específica y en función de los antecedentes causas secundarias. Colelitiasis, como hallazgo incidental.